Hallazgos: Árbol traqueobronquial principal permeable. No se observan focos de condensación ni nódulos pulmonares mayores de 5 mm. Atelectasias subsegmentarias bibasales, mayores a izquierda, y lingular. Opacidad mal definida en los segmentos basales del LII que puede corresponder un foco de condensación en resolución Cámaras cardiacas de tamaño conservado. Grandes vasos mediastínicos sin alteraciones. Tronco de la arteria pulmonar de 31 mm de diámetro. No se observan linfonodos mediastínicos aumentados de tamaño. Superficie pleural y pericardio sin alteraciones. Esqueleto torácico sin lesiones.
Impresión diagnóstica: Aumento del calibre del tronco de la arteria pulmonar, lo que puede estar en contexto de hipertensión pulmonar. Opacidad mal definida en los segmentos basales del LII que puede corresponder a foco de condensación en fase de resolución